Informe de TC de tórax

Hallazgos:
Árbol traqueo-bronquial principal permeable. Pulmones adecuadamente insuflados. Áreas de enfisema centrolobulillar leve en ambos lóbulos superiores. Nódulo en vidrio esmerilado de 4 mm (Imagen 42) en el segmento anterior del lóbulo superior derecho. Atelectasias subsegmentarias bibasales. Pequeños nódulos calcificados de hasta 3 mm en el lóbulo medio y língula, sin significado patológico. Superficies pleurales y pericardio sin alteraciones. Corazón aumentado de tamaño a expensas de cavidades derechas y aurícula izquierda. Grandes vasos mediastínicos de trayecto normal. Dilatación del tronco de la arteria pulmonar, mide 37 mm y de las arterias intelobares. Pequeña calcificación en la pared de la arteria para el lóbulo inferior izquierdo. Linfonodos paratraqueales superiores y subcarinales de hasta 10 mm. Asas metálicas de esternotomía en esternón. Marcapasos en región subclavicular izquierda, con electrodo de estimulación en ventrículo derecho. Esqueleto torácico sin lesiones traumáticas ni destructivas. Cambios degenerativos en columna dorsal.

Impresión diagnóstica:
Signos de hipertensión pulmonar. Cardiomegalia a expensas de cavidades derechas y aurícula izquierda. Enfisema pulmonar centrolobulillar leve.